Tomografía computada de tórax

Descripción de hallazgos:
Vía aérea principal permeable con secreciones traqueales. No se observa imágenes de condensación ni nódulos sospechosos. Superficies pleurales y pericardio sin alteraciones. Grandes vasos mediastínicos de calibre conservado. Corazón de tamaño normal. Sin derrame pericárdico. No se observan linfonodos mayores de 10 mm. No se observan lesiones óseas destructivas en el esqueleto torácico.

Impresión:
Sin hallazgos patológicos.